Descripción de hallazgos:
Vía aérea principal permeable. Atelectasia parcial de los lóbulos inferiores. No se observa nódulos pulmonares sospechosos. Pequeños nódulos calcificados en el lóbulo superior izquierdo, benignos. Derrame pleural laminar bilateral, algo mayor a izquierda. Grandes vasos del mediastino permeables y de calibre conservado. Corazón de tamaño normal. Linfonodos mediastínicos de tamaño normal, algunos calcificados en la región paratraqueal inferior izquierda. No se visualiza el lóbulo tiroideo izquierdo. Sonda enteral avanzada a abdomen. Enfisema de partes blandas en la pared torácica derecha. Esqueleto torácico sin lesiones destructivas.

Impresión:
Atelectasias bibasales y derrame pleural laminar bilateral.